Tomografía computada de tórax

Hallazgos:
Aorta torácica de calibre y trayecto conservados en todos sus segmentos. Medidas de la aorta: Segmento Medida (mm) Anillo valvular aórtico 27 Porción sinusal 31 Unión sino-tubular 30 Aorta ascendente proximal 31 Aorta ascendente distal 28 Arco aórtico transverso 27 Arco aórtico distal 28 Istmo 26 Aorta descendente 24 Aorta infradiafragmática 25 Aorta a la altura del tronco celíaco 24 Aorta a la altura de la arteria mesentérica superior 22 Aorta a la altura de las arterias renales 21 Aorta infrarrenal 20 Tronco de la arteria pulmonar de 24 mm de diámetro. Corazón de tamaño normal. Cambios post quiúrgicos en válvula mitral. Linfonodo paratraqueal inferior derecho aumento de tamaño, mide 12 mm y subcarinal de 11 mm de diámetro menor. Se identifican además linfonodos hiliares bilaterales aumentados de tamaño. Superficies pleurales y pericardio sin alteraciones. Electrodos de estimulación perocárdica. Árbol traqueo-bronquial principal permeable. Con escaso contenido intraluminal a nivel de la tráquea Pulmones sin imágenes de condensación Se observan tres nódulos pulmonares izquierdos poligonales en relación a cisura mayor, de 7.4mm ( imagen 132/246),de 4.5 mm ( imagen 122/246), y de 5.6 mm( imagen 97/246) esta ultima calcificada. Opacidades en vidrio esmerilado en el aspecto dorsal e inferior de ambos campos pulmonares, pueden corresponder a fenómenos hipoventilatorios. Esqueleto torácico sin lesiones. Suturas metálicas en línea media esternal, continuas. Higado de forma , tamaño conservado , con disminución de la atenuación del parénquima. No se identifican lesiones focales Quiste renal derecho, de 17 mm de diámetro mayor

Impresión:
Examen sin evidencias de formaciones aneurismáticas, flaps de disección ni signos de trombosis. Cambios postquirúrgicos en relación a válvula mitral Linfonodos hiliares bilaterales y mediastinos paratraqueal inferior derecho y subcarinal aumentado de tamaño , inespecíficos Nódulos pulmonares izquierdo , que por su morfología impresionan como linfonodos. Esteatosis hepática difusa Quiste renal derecho , Bosniak I